Hallazgos: Árbol tráqueo-bronquial principal permeable. Ascenso del hemidiafragma izquierdo. Grandes vasos mediastínicos de trayecto y calibre normal. En ambas bases pulmonares se observan la presencia de pequeños focos de condensación, áreas en vidrio esmerilado y leve derrame pleural, levemente de mayor a izquierda. Banda atelectásica basal derecha. No se observa linfonodos mediastínicos aumentados de tamaño. Corazón de tamaño normal. Nódulo tiroideo izquierdo, mide 39.5 x 25 mm.
Impresión diagnóstica: Condensaciones bibasales. Banda atelectásica basal derecha. Leve derrame pleural bilateral. Nódulo tiroideo izquierdo.